Informe de TC de tórax

Hallazgos:
Leve disminución de las opacidades en vidrio esmerilado bilaterales y del engrosamiento septal. Se ha resuelto el derrame pleural bilateral. Persisten dos pequeños focos de condensación peribroncovasculares en el segmento basal posterior del lóbulo inferior derecho, sin cambios. Grandes vasos mediastínicos permeables. Dilatación de las cámaras cardíacas izquierdas. Disminución leve de tamaño de las adenopatías mediastínicas. Resto del examen sin nuevos hallazgos relevantes que consignar.